Hallazgos:
Examen técnicamente adecuado, con buena opacificación de la arteria pulmonar y sus ramas. Artefacto de movimiento. En éstas condiciones, no se observan defectos de llene en el árbol arterial pulmonar compatibles con trombos. Tronco de la arteria pulmonar de aproximadamente 27 mm de diámetro. Cámaras cardiacas de tamaño conservado, con relación VD/VI < 1. Grandes vasos mediastínicos sin alteraciones. Ateromatosis aórtica parcialmente calcificada. No se observan linfonodos mediastínicos aumentados de tamaño. Superficies pleurales y pericardio sin alteraciones. Árbol traqueo-bronquial principal permeable. Nódulos en vidrio esmerilado de 4 mm, uno en segmento superior del lóbulo inferior derecho (imagen 131) y otro en segmento basal lateral del lóbulo inferior izquierdo (imagen 163). No han aparecido nuevos nódulos. No se identifican imágenes de condensación. Trazas de enfisema centrolobulillar, sin cambios. Masa de aspecto neoplásico en el cuadrante supero externo de la mama derecha de aproximadamente 30 x 32 mm. Masa de partes blandas comprometiendo el cuerpo vertebral y región paravertebral izquierda de D8, con extensión al canal raquídeo, sugerente de implantes secundarios sin cambios significativos respecto estudio previo. Lesiones osteolíticas en los cuerpos vertebrales y elementos posteriores sin cambios. no han aparecido nuevas lesiones óseas destructivas. Resto del estudio sin cambios.

Impresión diagnóstica:
Examen sin evidencias de tromboembolismo pulmonar. Masa de aspecto neoplásico mamaria derecha, con implante metastásico vertebral D8 con invasión al canal raquídeo, sin cambios significativos respecto estudio previo. Resto sin cambios.